Hallazgos: Tubo traqueal con extremo distal a 2 cm de la carina. El balón se observa relativamente sobre expandido, incrementando el diámetro de la tráquea a este nivel. Escasas secreciones en el lumen de la tráquea y algunos bronquios subsegmentarios distales basales. Pulmones poco insuflados, atelectasia pasiva de aspecto posterior de lóbulos superiores, y la totalidad de ambos lóbulos inferiores a ambos lados. Derrame pleural bilateral severo, con densidad cercana a la del agua, y sin evidencia de encapsulamiento. Corazón y vasos del mediastino de calibre y trayecto conservados. Adenopatía epi pericárdica derecha de 10 mm. No observo neumotórax. Sonda enteral por esófago torácico con extremo distal dirigido al abdomen. Vías venosas yugulares bilaterales, ambos con extremo distal en la vena cava superior. Pericardio fino y sin derrame.
Impresión: Atelectasia pasiva parcial de lóbulos superiores y total de lóbulos inferiores ambos lados. Sobre expansión de balón de tubo endotraqueal. Derrame pleural severo bilateral.